TC de tórax
Descripción de hallazgos: Aorta torácica permeable, no se observa flap de disección, hematoma intramural ni cambios inflamatorios perivasculares. Extensas placas de ateroma parietales aórticas y en el origen de troncos supraaórticos, calcificadas y no calcificadas, en la aorta descendente de superficie ulcerada, destacando una placa ulcerada asociada a una dilatación sacular de la aorta en su pared lateral derecha parcialmente trombosada a nivel de la crura diafragmática, alcanzando el vaso un diámetro máximo de 55 mm a este nivel. No se observa cambios inflamatorios del tejido adiposo adyacentes a la dilatación ni cambios en su densidad tras la administración de medio de contraste. Origen de arterias coronarias y troncos supraaórticos permeables. Tronco arterial pulmonar de calibre conservado, sin trombos en sus ramas principales. Corazón con dilatación de la aurícula izquierda y aumento de grosor de la pared del VI. Calcificación del anillo mitral y en arterias coronarias. No se observa derrame pericárdico. Calcificación en relación a los músculos papilares izquierdos. No se observaron adenopatías mediastínicas. Leve derrame pleural derecho. Gran masa sólida hipervascular en la pared torácica derecha posterolateral y superior, en relación al cuarto arco costal derecho, mide aproximadamente 9,7 x 16.5 cm, de márgenes bien definidos, lobulados, presenta calcificaciones periféricas, compromete la grasa extrapleural, comprime el lóbulo superior derecho, determina completa osteólisis de dicha costilla y alcanza el plano muscular intercostal, donde recibe importantes aferentes arteriales de la pared torácica, ramas de arteria subclavia derecha. Acuñamiento de cuerpo vertebral T12, con preservación del muro posterior vertebral. Vía aérea principal permeable. No se observa focos de condensación ni nódulos de carácter sospechoso. Enfisema pulmonar paraseptal leve y centrolobulillar moderado. Bandas atelectásicas bibasales. Ascenso de la cúpula frénica derecha.
Impresión: Gran masa sólida osteolítica costal derecha de aspecto neoplásico. Extensa ateromatosis aórtica, con placas ulceradas en aorta descendente y aneurisma sacular de la aorta diafragmática, según lo descrito. Dilatación auricular izquierda e hipertrofia ventricular izquierda. Leve derrame pleural derecho. Ateromatosis coronaria. Enfisema pulmonar.